Tomografía computada de tórax

Descripción de hallazgos:
Insuflación pulmonar adecuada. No han aparecido nódulos pulmonares. No se observa derrame pleural. Cámaras cardíacas de tamaño normal. Grandes vasos mediastínicos sin alteraciones. Linfonodos mediastínicos sin cambios. No se observa lesión ósea en el esqueleto visible. Catéter de quimioterapia con su extremo distal en vena cava superior.